Informe de TC de tórax
Hallazgos: Examen con artefacto por movimiento respiratorio, escasa opacificación de las ramas distales de la arteria pulmonar. No se observan defectos de llene en el árbol arterial pulmonar compatibles con trombos. Tronco de la arteria pulmonar de 24 mm de diámetro. Cámaras cardiacas de tamaño conservado, con relación VD/VI < 1. Calcificaciones en vasos coronarios. Placas de ateromatosis parcialmente calcificada en aorta. Adenopatías paratraqueales inferiores e hiliares izquierdas de similar tamaño. Superficies pleurales y pericardio sin alteraciones. Árbol traqueo-bronquial principal persiste permeable. Pulmones poco insuflados. Leve aumento de extensión de los focos de condensación y vidrio esmerilado, especialmente en los lóbulos inferiores, con mayor componente de condensación en estos últimos. Esqueleto torácico sin lesiones agresivas.
Impresión: Examen sin evidencias de tromboembolismo pulmonar. Leve aumento de tamaño de los focos de condensación y vidrio esmerilado. Resto sin variaciones significativas.